TC de tórax
Hallazgos: Deformidad de la pared torácica anterior caracterizada por una depresión del esternón, determinando un diámetro ántero posterior mínimo de 52 mm en inspiración y 50 mm en espiración, con un índice de Haller de 4,3 y 4,8 respectivamente. Esta depresión impronta la pared anterior del ventrículo derecho y está en íntimo contacto con la aurícula derecha. El esternón presenta una inclinación a derecha de 20°. Corazón de tamaño normal. Leve cantidad de líquido pericárdico. Árbol traqueo-bronquial principal permeable. Pulmones sin imágenes de condensación ni nódulos. Banda atelectásica basal izquierda. Superficies pleurales sin alteraciones. Grandes vasos mediastínicos de trayecto y calibre normales. No se observan linfonodos mediastínicos aumentados de tamaño.
Impresión diagnóstica: Pectus excavatum.